Informe de TC de tórax
Hallazgos: Drenaje pleural izquierdo, colección abdominal no resuelta. Hallazgos. Vía aérea principal permeable. Atelectasia de gran parte del lóbulo inferior izquierdo y atelectasias subsegmentarias en el lóbulo inferior derecho. Leve a moderado neumotórax izquierdo; moderada cantidad líquido pleural izquierdo, con densidad de agua, impresiona libre en el lóbulo superior, mientras que hay un bolsillo de menor tamaño (13 mm de espesor máximo) con algunas burbuja de gas y realce de las hojas pleurales en el receso lataral basal. No se observa derrame ni neumotórax a derecha. Nódulo tiroideo derecho posterior y otros nódulos pequeños en el lóbulo izquierdo. Grandes vasos mediastínicos permeables y de calibre normal. Corazón de tamaño normal, no se observa derrame pericárdico. Tampoco se observa adenopatías. Sonda enteral avanzada a abdomen. Clips metálicos mamarios derechos. No se observa lesiones óseas de carácter agresivo. Tubo pleural izquierdo con extremo distal en el la cisura mayor, hacia posterior.
Impresión diagnóstica: Moderado hidroneumotórax izquierdo. Atelectasia del lóbulo inferior izquierdo. Pequeños nódulos tiroideos.